Tomografía computada de tórax
Descripción de hallazgos: Tráquea y bronquios principales permeables, de calibre normal. Desplazamiento de la tráquea y tiroides a la derecha, sin factor de efecto de masa evidente. Pulmones hipoinsuflados, con bandas atelectásicas subsegmentarias bilaterales. En el segmento posterior del lóbulo superior derecho y en segmento basal lateral de la inferior izquierda se identifican nódulos calcificado de hasta 6 mm, compatible con granuloma. Sin condensación, derrame pleural ni neumotórax. No se observa linfonodos mediastínicos mayores de 10 mm. Corazón de tamaño normal. Sin derrame pericárdico. Grandes vasos mediastínicos de trayecto y calibre normal. Fractura consolidada de la séptima costilla derecha, se observan densidades lineales del parénquima pulmonar a ese nivel, posiblemente fibrocicatriciales. Deformidad del cuello de la séptima costilla de ambos lados y de la octava costilla izquierda, con angulación de sus corticales, que pude corresponder a fracturas incompletas.
Impresión: Deformidad del cuello de la séptima costilla de ambos lados y de la octava costilla izquierda, con angulación de sus corticales, que pude corresponder a fracturas incompletas.